Tomografía computada de tórax

Descripción de hallazgos:
Vía aérea central permeable. Engrosamiento bronquial. Bronquiectasias y engrosamiento pleuroparenquimatoso en ambos ápices pulmonares que determinan diminución de volumen de ambos lóbulos superiores, de aspecto cicatricial. Bandas atelectásicas bilaterales en lóbulo medio, língula y ambos lóbulos inferiores, mayor en base izquierda. No se observan focos de condensación ni nódulos pulmonares mayores de 5 mm de aspecto sospechoso. No se observa derrame pleural significativo. Leve derrame pericárdico. Grandes vasos mediastínicos de calibre conservado. Escasas placas ateromatosas calcificadas en aorta torácica descendente. Corazón de tamaño normal. No se identifican linfonodos mediastínicos mayores de 10 mm. Algunos linfonodos en mediastino y axilares parcialmente calcificado. Esqueleto torácico sin lesiones de aspecto agresivas evidentes. Lesión esclerótica en quinto arco costal derecho, que puede corresponder a un foco enostosis. Vía venosa yugular derecha, con extremo distal en aurícula derecha.

Impresión diagnóstica:
Bronquiectasias bilaterales. Leve derrame pericárdico. Ateromatosis aórtica.